Tomografía computada de tórax

Hallazgos:
Árbol tráqueo-bronquial principal permeable. Grandes vasos mediastínicos de trayecto y calibre normal. Patrón reticular intralobulillar asociado a bronquioloectasias y bronquiectasias de traccion, con una gradiente ápico-basal y preodominio posterior. No se observan panalización. No se observa derrame pleural. Linfonodos mediastínicos paratraqueales derechos de hasta 9 mm. Corazón de tamaño norma, sin derrame pericardico.

Impresión diagnóstica:
Signos de enfermedad pulmonar difusa con fibrosis pulmonar . Patrón de posible UIP.